TC de tórax
Hallazgos: Examen con artefacto de movimiento cardíaco, buena opacificación de la arteria pulmonar y sus ramas. No se observa defectos de llene en el árbol arterial pulmonar compatibles con trombos. Tronco de la arteria pulmonar de 25 mm de diámetro. Cámaras cardiacas de tamaño conservado, con relación VD/VI < 1. Restantes vasos mediastínicos sin alteraciones. No se observa linfonodos mediastínicos aumentados de tamaño. Superficies pleurales y pericardio sin alteraciones. Árbol traqueo-bronquial principal permeable. Pulmones sin imágenes de condensación. Nódulo de 4 mm en la língula (imagen 170) y otro nódulo sólido de 5 mm subpleural en lóbulo medio (imagen 178), ambos sin cambios significativos respecto a estudio previo. Tenue vidrio esmerilado bilateral y algunas opacidades irregulares subpleurales bibasales, que a derecha, impresionan dadas por hipoinsuflación pero a izquierda se asocian a dilatación bronquial y bronquiolar. Tenue mosaico en los lóbulos superiores, inespecífico. Esqueleto torácico sin lesiones traumáticas ni infiltrativas evidentes. Pequeña hernia hiatal por deslizamiento.
Impresión: Examen sin evidencias de tromboembolismo pulmonar. Mínimos cambios fibróticos pulmonares basales izquierdos. Pequeña hernia hiatal por deslizamiento.